TC DE TÓRAX
ANTECEDENTES: Control empiema pleural en tratamiento. Se compara con tomografía del 18 de julio de 2018.
DESCRIPCIÓN DE HALLAZGOS: Dilatación bronquial cilíndrica basal izquierda. Ha disminuido significativamente el derrame pleural derecho, actualmente es leve y se ubica principalmente en la región inferior. Se ha resuelto el derrame pleural izquierdo. Atelectasia y condensación en segmentos basales del lóbulo inferior y lóbulo medio. Ascenso del hemidiafragma derecho. En el lado izquierdo ha disminuido la atelectasia del lóbulo inferior. Persisten opacidades de relleno alveolar en el segmento basal anteromedial y lateral del LI, y en el segmento anterior del LSI, de menor densidad y tamaño. Opacidad nodular superior izquierda de 9 mm (imagen 57). Aorta torácica y arteria pulmonar sin cambios. Vía venosa en vena cava superior. Corazón de tamaño normal. No se observan adenopatías mediastínicas o hiliares. Han disminuido de tamaño los ganglios mediastínicos. Fractura por aplastamiento de cuerpo vertebral dorsal inferior sin cambios.
IMPRESIÓN: Disminución significativa del derrame pleural derecho. Regresión del derrame pleural izquierdo. Disminución de los focos de condensación y de las atelectasias pulmonares. Resto del estudio sin variaciones.